TOMOGRAFÍA COMPUTADA DE TÓRAX

HALLAZGOS:
Árbol tráqueobronquial principal permeable. Grandes vasos mediastínicos de trayecto y calibre normal. Pequeñas placas de ateroma calcificado en el arco aórtico. Pulmones bien insuflados, sin focos de condensación ni nódulos. No se observa derrame pleural ni neumotórax. Linfonodos mediastínicos de tamaño normal. Corazón de tamaño normal. Incidentalmente se observa a nivel hepático 3 lesiones focales hipodensas, la mayor de ellas mide 41 mm y está ubicada en el lóbulo caudado, probablemente corresponden a quistes simples hepáticos.

IMPRESIÓN:
Ateromatosis aórtica. Lesiones focales hepáticas que pueden corresponder a quistes simples, se sugiere estudiar dirigidamente.